INFORME DE TC DE TÓRAX

HALLAZGOS:
Masa pulmonar central en el lóbulo superior derecho, de bordes espiculados, que realza en forma heterogénea con el medio de contraste, con áreas centrales hipodensas de aspecto necrótico, mide 46 x 57 mm aproximadamente en el plano axial. La masa determina amputación del bronquio para el lóbulo superior derecho y de las estructuras vasculares de dicho lóbulo, rodea la tráquea inferior, extendiéndose hacia el mediastino subaórtico y subcarinal, invadiendo la carina. Se encuentra en estrecha relación con la vena cava superior, infiltrándola y colapsándola casi en su totalidad, con paso filiforme del medio de contrasta hacia la aurícula derecha. Esta masa también amputa el cayado de la vena ácigos y se acompaña de trombosis parcial excéntrica hacia craneal hasta la vena yugular interna ipsilateral, segmento proximal de la vena subclavia y vena braquiocefálica izquierda, asociado la presencia de extensas colaterales mediastínicas y de la pared torácica, que llevan la mayor parte del flujo venoso hacia la vena cava inferior. Dos nódulos sólidos de 3 mm en el lóbulo superior derecho (imágenes 77 y 85) y de 2 y 4 mm en lóbulo superior izquierdo (imágenes 98 y 172) Engrosamiento septal y del intersticio axial en el lóbulo superior derecho, asociado a opacidades parcheadas en vidrio esmerilado. Enfisema centrolobulillar moderado. Derrame pleural moderado a derecha y leve a izquierda, sin signos de complicación. No se observa nódulos pleurales. Derrame pericárdico leve. Corazón de tamaño normal. Menor de calibre comparativo de la arteria pulmonar derecha respecto a su contralateral, presenta una imagen lineal hipodensa compatible con restos de trombos antiguos. El tronco pulmonar es de calibre normal. Linfonodo subaórtico de 9 mm. No se observa imágenes infiltrativas óseas torácicas.

IMPRESIÓN:
Masa pulmonar de aspecto neoplásico del lóbulo superior derecho, según lo descrito. Trombosis venosa profunda de cava superior, yugular y subclavia derechas y braquiocefálica izquierda. Tromboembolismo pulmonar crónico derecho. Derrame pleural bilateral y derrame pericárdico. Compromiso intersticial del lóbulo superior derecho, que puede corresponder a edema o linfangitis. Pequeños nódulos pulmonares bilaterales, inespecíficos. Enfisema pulmonar.